Tomografía computada de tórax
Antecedentes clínicos: Tabaquismo crónico. No se cuenta con exámenes previos.
Hallazgos: Vía aérea principal permeable. No se observa focos de condensación. Enfisema centrolobulillar confluente y paraseptal leve, de predominio en lóbulos superiores. Nódulo pulmonar sólido, ovalado, de 9 mm, en el segmento anterior del lóbulo superior derecho (imagen 122). Otro nódulo sólido de 6 mm en el mismo segmento (imagen 113). Varios pequeños nódulos calcificados bilaterales, benignos. No se observa derrame pleural ni nódulos pleurales. Extensas calcificaciones parietales aórticas, también hay calcificaciones en los troncos supraaórticos. Dilatación sacular del arco aórtico, de aproximadamente 17 mm, por 9 mm de profundidad. Corazón de tamaño normal, extensas calcificaciones en arterias coronarias. No se observa derrame pericárdico. Glándula tiroides algo aumentada de tamaño. Linfonodos mediastínicos menores de 10 mm, algunos calcificados. No se observa lesiones óseas de carácter agresivo. Fractura por aplastamiento del cuerpo vertebral T6. Fractura con signos de consolidación en evolución del séptimo arco costal anterior derecho y fracturas también con signos de consolidación en evolución del cuarto al 9º arco costales anteriores izquierdos, sin desplazamiento significativo de los segmentos óseos.
Impresión: Extenso enfisema pulmonar. Nódulos pulmonares del lóbulo superior derecho, de naturaleza indeterminada. Extensa ateromatosis aortocoronaria. Aneurisma sacular del arco aórtico. Fractura de cuerpo vertebral dorsal y fracturas costales bilaterales.